TC de tórax

Hallazgos:
Bronquiectasias quísticas y varicosas en el lóbulo superior e inferior derecho. La de mayor tamaño se ubica en el segmento superior del lobulo inferior , de aproximadamente 3 cm de diámetro. Bandas atelectásicas cicatriciales en el lóbulo superior e inferior derecho. Nódulos subpleurales de 8 mm de diámetro en el lóbulo medio y 5 mm en el lóbulo inferior derecho sin cambios. Nódulo de 3 mm de diámetro en el segmento superior del lóbulo inferior izquierdo, sin variaciones. Nódulo de 3 mm en el segmento basal anteromedial del lóbulo inferior izquierdo también sin variaciones. El árbol traqueobronquial principal se observa permeable. No se observa linfonodos mediastínicos aumentados de tamaño. Lesion hipodensa hepatica que mide 27 x 75 mm. , de pared parcialmente calcificada, sin cambios.

Impresión diagnóstica:
Bronquiectasias en los lugares mencionados. Pequeños nódulos pulmonares de naturaleza indeterminada sin cambios con respecto a tomografía previa.